TC de tórax
Descripción de hallazgos: Examen con artefacto de movimiento respiratorio. Vía aérea principal permeable, con algunas secreciones traqueales. Focos de vidrio esmerilado y relleno alveolar bilaterales, que afectan todos los lóbulos pulmonares, de distribución predominantemente periférica y discreto mayor compromiso en las regiones basales. No se observa derrame pleural ni neumotórax. Leve dilatación del tronco de la arteria pulmonar, mide 30 mm. Restantes grandes vasos mediastínicos de calibre normal. Ateromatosis aórtica y de vasos supraaórticos. Corazón aumentado de tamaño. No se observa derrame pericárdico. Ateromatosis coronaria. Adenopatía aortopulmonar de 12 mm. No se aprecian lesiones óseas de carácter agresivo. Fracturas antiguas en el aspecto lateral de los arcos costales derechos. Nefrolitiasis derecha de 4 mm, no obstructiva. Divertículos colónicos no complicados.
Impresión diagnóstica: Neumonía multifocal, con patrón altamente sugerente de COVID-19. Leve dilatación del tronco de la arteria pulmonar, inespecífico. Adenopatía mediastínica. Ateromatosis aortocoronaria y de vasos supraaórticos. Pequeña nefrolitiasis derecha no obstructiva. Divertículos colónicos no complicados.